Informe de TC de tórax
Descripción de hallazgos: Examen técnicamente adecuado, con buena opacificación de la arteria pulmonar y sus ramas. No se observan defectos de llene en el árbol arterial pulmonar compatibles con trombos. Tronco de la arteria pulmonar de 29 mm de diámetro. Cámaras cardiacas de tamaño conservado, con relación VD/VI < 1. Grandes vasos mediastínicos sin alteraciones. Como variante anatómica se aprecia origen bovino de la arteria carótida común izquierda. No se observan linfonodos mediastínicos aumentados de tamaño. Pericardio sin alteraciones. Árbol traqueo-bronquial principal permeable. Pulmones parcialmente insuflados. Atelectasia de los segmentos posterior y lateral del LID y condensación-atelectasica del LII. Leve derrame pleural bilateral, mayor a izquierda. Esqueleto torácico sin lesiones.
Impresión: Examen sin evidencias de tromboembolismo pulmonar. Atelectasia de los segmentos posterior y lateral del LID y condensación-atelectasica del LII. Leve derrame pleural bilateral, mayor a izquierda.